Informe de TC de tórax

Antecedentes clínicos:
Sospecha de apendicitis aguda, asocia cuadro respiratorio y disnea progresiva.

Hallazgos:
Vía aérea principal permeable. Pulmones normalmente insuflados, no se observan condensaciones. Nódulo pulmonar solido de 6 mm en segmento basal posterior del lóbulo inferior izquierdo (imagen de 215). Pericardio fino. No se observa derrame pleural ni engrosamiento pleural. Corazón de tamaño normal. Grandes vasos mediastínicos permeables, de calibre y trayecto normales. Tronco de la arteria pulmonar de 20 mm de diámetro. No se observan linfonodos mediastínicos aumentados de tamaño. Espondilosis dorsal, no se observan lesiones óseas traumáticas ni destructivas en el esqueleto torácico.

Impresión:
Nódulo pulmonar sólido en el lóbulo inferior izquierdo, indeterminado, se sugiere controlar en 12 meses.